Descripción de hallazgos:
Vía aérea central permeable. No identifico focos de condensación. Pequeño nódulo de 3 mm en el segmento basal anteromedial del lóbulo inferior izquierdo (182). Tenues opacidades periféricas en vidrio esmerilado en las bases pulmonares y lóbulo superior izquierdo. No se observa derrame pleural. Engrosamiento pleural focal de 2 mm de espesor basal posterior derecho. Corazón de tamaño normal, sin derrame pericárdico. Grandes vasos mediastínicos de calibre normal. Masa con densidad de partes blandas en el mediastino prevascular lateralizada a izquierda, bien delimitada y densidad algo heterogénea, sin calcificaciones ni áreas quísticas, mide aproximadamente 78 x 64 x 69 mm en los ejes transverso, anteroposterior y cefalocaudal respectivamente. Contacta tronco y rama izquierda de la arteria pulmonar, pleura parietal anterior y mediastínica izquierdas, sin un claro plano de clivaje adiposo con estas estructuras e impronta el arco aórtico. No se identifican adenopatías mediastínicas. Nódulo calcificado axilar izquierdo de 14 mm. Sin lesiones óseas de aspecto agresivo.

Impresión:
Masa mediastínica prevascular izquierda, de aspecto neoplásico, pudiera corresponder a una neoplasia tímica. Pequeño nódulo pulmonar basal izquierdo, de naturaleza indeterminada. Pequeños focos periféricos de vidrio esmerilado bibasales, inespecíficos, que podrían ser de origen inflamatorio.